Tomografía computada de tórax
Hallazgos: Se observa tórax con morfología de Pectum excavatum con índice de HALLER: 3,1. Su diámetro mediastínico menor a nivel de apéndice xifoides es de 9 cm. Se observa un Tilt esternal. Vía aérea principal permeable. No se observan focos de condensación en el parénquima pulmonar. No se observan nódulos pulmonares mayores de 3 mm. No se observa derrame pleural. Superficies pleurales sin alteraciones. Corazón de tamaño normal. No se observa derrame pericárdico. No se observan linfonodos mediastínicos aumentados de tamaño. No se observan fracturas costales.
Impresión: Pectum excavatum.